TC de tórax

Hallazgos:
Vía aérea principal permeable. Leve dilatación bronquial cilíndrica en las bases pulmonares y bronquiectasias varicosas aisladas en el lóbulo superior derecho, sin cambios. Se identifican múltiples focos de condensación y en menor medida vidrio esmerilado en todos los lóbulos pulmonares de predominio peribroncovascular, el mayor de ellos en el lóbulo inferior izquierdo, de mayor extensión que en examen previo. Algunos de estos focos presentan cavitaciones de hasta 4 mm. No se identifica el nódulo del segmento basal anteromedial del lóbulo inferior izquierdo descrito todo en estudio previo. Mínimo derrame pleural izquierdo, menor que estudio previo. No se observa neumotórax. Grandes vasos mediastínicos de trayecto calibre normal. Ateromatosis aórtica de vasos supraaórticos y arteria coronaria, con placas hipodensas parcialmente calcificadas en aorta descendente. Corazón de tamaño levemente aumentado, a expensas de cavidades izquierdas, sin cambios. No se observa derrame pericárdico. Hernia hiatal por deslizamiento, con fondo gástrico ascendido al tórax. Adenopatías mediastínicas paratraqueal inferior derecha y subcarinales de hasta 12 mm. Esófago dilatado con contenido líquido y son de alimentación con su extremo distal en cuerpo gástrico Sin lesiones óseas de carácter agresivo. Hipercifosis dorsal mayor que en estudio previo.

Impresión:
Focos de condensación y vidrio esmerilado multifocales de probable etiología inflamatoria infecciosa. Bronquiectasias bilaterales, sin cambios. Minimo derrame pleural izquierdo. Adenopatías mediastínicas. Ateromatosis aortocoronaria.